TOMOGRAFÍA COMPUTADA DE TÓRAX
DESCRIPCIÓN DE HALLAZGOS: Árbol traqueo-bronquial principal permeable. Pulmones adecuadamente insuflados, sin imágenes de condensación ni nódulos mayores de 4 mm. Superficies pleurales y pericardio sin alteraciones. Corazón de tamaño normal. Grandes vasos mediastínicos de trayecto y calibre normales. Tronco de la arteria pulmonar mide 25 mm Linfonodo retrocrucral de izquierdo de 6 mm y subcararinal de 9 mm. Linfonodos axilares menores de 10 mm Glándula tiroidea sin alteraciones. Esqueleto torácico sin lesiones traumáticas ni infiltrarías evidentes.
IMPRESIÓN: Examen sin hallazgos de significado patológico.